Hallazgos:
No se observan focos de condensación. Nódulo pulmonar calcificado de 6 mm a nivel del segmento inferior de la língula (IMG 130). Superficies pleurales sin alteraciones, no se observa derrame pleural. Mínimo derrame pericárdico laminar. Corazón de tamaño normal. Grandes vasos mediastínicos de trayecto y calibre normales. No se observan linfonodos mediastínicos aumentados de tamaño. Esqueleto torácico sin lesiones de aspecto agresivo.